Descripción de hallazgos: Árbol traqueo-bronquial principal permeable. Mínimo enfisema pulmonar de predominio paraseptal. No se observan imágenes de condensación ni nódulos pulmonares sospechosos. Pequeño nódulo pulmonar de 3 mm en el segmento basal lateral del lóbulo inferior derecho (imagen 94). Superficies pleurales y pericardio sin alteraciones. Corazón de tamaño normal. Ateromatosis coronaria calcificada. Grandes vasos mediastínicos de trayecto y calibre normales. Leve ateromatosis aortica calcificada. No se observa linfonodos mediastínicos mayores de 10 mm. Esqueleto torácico sin lesiones traumáticas ni infiltrativas evidentes. Imágenes hipodensas hepáticas de aspecto quístico, la mayor de 21 mm en el segmento VIII.
Impresión: Mínimo enfisema pulmonar. Ateromatosis coronaria y aórtica calcificada.